Descripción de hallazgos: Tráquea y bronquios permeables y de calibre normal. Leve engrosamiento bronquial de las regiones centrales de ambos pulmones. Enfisema pulmonar centro lobulillar de predominio en las regiones superiores de ambos pulmones. No se observan nódulos pulmonares. Pequeños granulomas derechos calcificados. Grandes vasos de configuración y calibre normal. Corazón de tamaño normal. No se observan linfonodos hiliares o mediastínicos aumentados de tamaño. Glándulas suprarrenales sin alteraciones. Opacidad lineal de aspecto atelectásico en el lóbulo superior izquierdo.
Impresión: Enfisema pulmonar.